Informe de TC de tórax

Hallazgos:
Árbol traqueo-bronquial principal permeable. No observo imágenes de condensación. Se observan al menos cuatro pequeños nódulos subpleurales. El mayor de ellos de 6 mm, redondeado y bien delimitado, se ubica en el lóbulo inferior derecho (imagen 261). Atelectasias subsegmentarias en lóbulos inferiores, lóbulos medio y lingular. Mínimo enfisema centrolobulillar. Superficies pleurales y pericardio sin alteraciones. Corazón de tamaño normal. Grandes vasos mediastínicos de trayecto y calibre normales. No se observa linfonodos mediastínicos aumentados de tamaño. Esqueleto torácico sin lesiones traumáticas ni infiltrativas evidentes.

Impresión:
Pequeños nódulos pulmonares inespecíficos.